TC de tórax
Hallazgos: Artefacto de movimiento que limita parcialmente el estudio. Vía aérea principal permeable, con escasas traqueales. Divertículo traqueal póstero-lateral derecho sin cambios. Persiste engrosamiento parietal bronquial difuso, de menor cuantía y de predominio en lóbulo inferior izquierdo. Se han resuelto en forma significativa los tapones mucosos y las opacidades en vidrio esmerilado, persistiendo en forma escasa en LII. No se ha agregado derrame pleural ni pericárdico. Corazón aumentado de tamaño. Tronco de la arteria pulmonar de 33 mm, sin cambios. Menor tamaño de las adenopatías mediastínicas e hiliar derecha, actualmente de hasta 10 mm. Resto sin cambios significativos.
Impresión: Resolución significativa de los signos de bronquiolitis infecciosa, persistiendo escasos en lóbulo inferior izquierdo. Menor tamaño de las adenopatías mediastínicas e hiliar derecha. Resto sin cambios significativos que consignar.